Informe de TC de tórax
Descripción de hallazgos: Tráquea y bronquios principales permeables. Pulmones sin condensaciones ni nódulos sospechosos. Bandas atelectásicas en lóbulo medio. Superficies pleurales conservadas, sin derrame. Grandes vasos mediastínicos de tamaño y trayecto conservado. Corazón de tamaño normal. Hipodensidad compatible con infiltración adiposa miocárdica. No se observan linfonodos mediastínicos aumentados de tamaño. Esqueleto visible sin lesiones infiltrativas. Esteatosis hepática severa.
Impresión: Banda atelectásica en el lóbulo medio. Esteatosis hepática severa.